Tomografía computada de tórax
Hallazgos: Examen con buena opacificación de la arteria pulmonar y sus ramas, no observando defectos de llene en el árbol arterial pulmonar compatibles con trombos. Tronco de la arteria pulmonar de 31 mm de diámetro. Cámaras cardiacas de tamaño conservado, con relación VD/VI < 1, no observando trombos intracavitarios. Aorta torácica de calibre normal, con finas calcificaciones en el arco y aorta descendente. Arteria subclavia derecha aberrante y origen desde un tronco único de ambas carótidas comunes. La arteria vertebral derecha nace desde la carótida común derecha. Linfonodos mediastínicos menores de 10 mm. Superficies pleurales y pericardio sin alteraciones. Árbol traqueo-bronquial principal permeable. Pulmones sin imágenes de condensación. Han aparecido tenues opacidades en vidrio esmerilado en la periferia de ambos lóbulos superiores y muy escasas en regiones medias y lóbulos inferiores. Nódulo en vidrio esmerilado en LSI de 6mm (imagen 92) y otro más sólido en segmento superior del LID (imagen 166), sin cambios (incluso respecto a estudio de 2008). Esqueleto torácico sin lesiones agresivas. Nódulo tiroideo derecho de 7 mm.
Impresión: Examen sin evidencias de tromboembolismo pulmonar. Opacidades pulmonares en vidrio esmerilado periféricas bilaterales, son sugerentes de neumonía covid 19. Leve ateromatosis aórtica. Nódulo tiroideo derecho.